Hallazgos: Examen limitado por artefacto de movimiento, sobre todo hacia las bases. Árbol traqueo-bronquial principal permeable. Pulmones adecuadamente insuflados, sin imágenes de condensación ni nódulos. Leve enfisema centrolobulillar bilateral, mayor hacia los lóbulos superiores. Superficies pleurales y pericardio sin alteraciones. Corazón de tamaño normal. Grandes vasos mediastínicos de trayecto y calibre normales. No se observan linfonodos mediastínicos aumentados de tamaño. Esqueleto torácico sin lesiones traumáticas ni infiltrativas evidentes. La lesión cervical descrita en TC de cuello compromete también el plano subcutáneo del tercio superior del esternón.
Impresión: Leve enfisema centrolobulillar.